TC de tórax

Hallazgos:
Examen con buena opacificación de la arteria pulmonar y sus ramas. No se observan defectos de llene en el árbol arterial pulmonar compatibles con trombos. Tronco de la arteria pulmonar de 27 mm de diámetro. Corazón aumentado de tamaño, con relación VD/VI menor a 1. Superficie pericárdica sin alteraciones. Clips metálicos de cirugía de revascularización miocárdica Grandes vasos mediastínicos de calibre conservados. Placas de ateroma calcificadas en aorta, vasos supraaórticos y coronarias. No se observan linfonodos mediastínicos aumentados de tamaño. Algunos linfonodos mediastínicos parcialmente calcificados. Leve derrame pleural bilateral. Árbol traqueo-bronquial principal permeable. Focos de condensación y vidrio esmerilado de similar distribución, de predominio periférico y en todos los lóbulos pulmonares, con menor cantidad de focos de condensación en el LSD. Engrosamiento septal liso y engrosamiento de del intersticio axial en ambos lóbulos inferiores, mayor a derecha, sin cambios. Leve enfisema centroacinar. En el esqueleto torácico no se observan lesiones óseas destructivas. Asas de alambre de esternotomía continuas.

Impresión:
Examen sin evidencias de tromboembolismo pulmonar. Neumopatía multifocal, de similar distribución, con disminución de algunos focos de condensacion principalemente en LSD. Cardiomegalia. Enfisema centroacinar. Leve derrame pleural bilateral. Resto del estudio sin cambios significativos.